Informe de TC de tórax

Hallazgos:
Examen técnicamente adecuado, con buena opacificación de la arteria pulmonar y sus ramas. No se observan defectos de llene en el árbol arterial pulmonar compatibles con trombos. Tronco de la arteria pulmonar de 31 mm de diámetro. Cámaras cardiacas de tamaño conservado, con relación VD/VI menos a 1. Superficie pericárdica sin alteraciones. Grandes vasos mediastínicos de calibre conservado. No se observa derrame pleural. Adenopatía subaórtica de 10 mm. No se observan adenopatías axilares. Árbol traqueo-bronquial principal permeable. Múltiples opacidades en vidrio esmerilado, en todos los lóbulos pulmonares, predominantemente periféricas y con algunos focos de condensación y bandas parenquimatosas, mayor en las bases. En el esqueleto torácico no se observan lesiones óseas destructivas. Cambios degenerativos dorsales. Vesícula con contenido denso y con un cálculo de hasta 18 mm. Pequeños focos de tejido graso adyacentes a la pared vesicular, que puede estar en contexto de colesterolosis. Nefrolitiasis puntiformes derecha de hasta 3 mm, no obstructiva.

Impresión:
Examen sin evidencias de tromboembolismo pulmonar. Neumopatía multifocal, con hallazgos altamente sospechosos de neumonia por COVID 19. Adenopatía subaórtica, pudiera ser reactiva. Leve dilatación del tronco de la arteria pulmonar. Pudiera traducir hipertensión pulmonar. Colecistolitiasis. Nefrolitiasis derecha, no obstructiva.